TC de tórax

Hallazgos:
Examen técnicamente adecuado, con buena opacificación de la arteria pulmonar y sus ramas. No se observan defectos de llene en el árbol arterial pulmonar compatibles con trombos. Tronco de la arteria pulmonar de 25 mm de diámetro. Cámaras cardiacas de tamaño conservado, con relación VD/VI < 1. Pericardio sin alteraciones. Aorta ascendente de calibre normal sin engrosamientos parietales. El arco aórtico es de calibre normal, sin engrosamientos parietales. Ambas arterias subclavias y el segmento visible de las carótidas comunes es permeable. Persiste leve engrosamiento de la carótida común izquierda, y mínima estenosis proximal de la carótida derecha, sin cambios. Prominencia de ambas arterias mamarias internas, que no ha variado. La aorta torácica descendente persiste estenótica, con el punto de mayor estrechez a nivel de la unión toracoabdominal, donde alcanza un diámetro de 5 mm, con posterior dilatación y estenosis del segmento abdominal. No hay cambios significativos de las zonas de estenosis, ni nuevos segmentos comprometidos. Árbol traqueo-bronquial principal permeable. No se identifican imágenes de condensación ni nódulos mayores de 5 mm. Banda atelectásica en relación al lóbulo inferior izquierdo. Superficie pleural sin alteraciones. No se observan linfonodos mediastínicos aumentados de tamaño. Esqueleto torácico sin lesiones traumáticas ni infiltrativas evidentes.

Impresión:
Examen sin evidencias de tromboembolismo pulmonar. Secuelas de vasculitis de grandes vasos con estenosis significativa de la aorta descendente torácica (seudo coartación) y abdominal suprarenal, que no presenta cambios significativos al respecto al estudio previo.